Tomografía computada de tórax

Hallazgos:
Árbol traqueo bronquial principal permeable. Leve dilatación bronquial cilíndrica en lóbulo medio y lóbulos inferiores. Pulmones sin focos de condensación. No se observa nódulos pulmonares. Densidades lineales de aspecto atelectásico - residual y algunas opacidades peribronquiolares, especialmente las bases, que no han variado significativamente. Se mantienen las atelectasias segmentarias en el lóbulo inferior derecho. No se observa derrame pleural ni neumotórax. Corazón con leve aumento de tamaño de las cámaras izquierdas, leve cantidad de líquido pericárdico. Grandes vasos mediastínicos permeables y de calibre normal. Ateromatosis aórtica. Linfonodos mediastínicos de tamaño normal. Cambios post quirúrgicos de esofagectomía y ascenso gástrico, con anastomosis esofagogástrica amplia, sin engrosamiento nodular perianastomótico. Abundante contenido líquido gástrico. Fractura de T9, acuñamiento anterior de T5 y secuelas de fractura del cuerpo del esternón, sin cambios. No han aparecido lesiones óseas de aspecto infiltrativo.

Impresión:
Examen sin cambios significativos y sin evidencias de recidiva o diseminación neoplásica.